TC de tórax

Descripción de hallazgos:
Árbol traqueo-bronquial principal permeable. Nódulo sólido periférico en el segmento apical el LSD de 13 mm (antes 8 mm) (imagen 33). Nódulo de 4 mm en el segmento anterior del LSD (imagen 72), sin cambios significativos. No se observa nuevos nódulos pulmonares. Tampoco focos de condensación. Imágenes lineales asociadas a bronquiectasias aisladas en el lóbulo superior izquierdo de aspecto secuelar. Persisten bandas de aspecto residual en el LM. No se evidencia derrame pleural. Corazón de tamaño normal. Calcificaciones coronarias. Aorta y arteria pulmonar de calibre normal. Placas parietales aórticas y de vasos supra-aórticos, sin cambios. No se aprecian adenopatías mediastínicas. Esqueleto torácico sin lesiones traumáticas ni infiltrativas evidentes. Reservorio de QT con catéter en VCS, sin cambios.

Impresión:
Aumento de tamaño de nódulo del lóbulo superior derecho.